TC de tórax

Hallazgos:
Árbol traqueo-bronquial principal permeable. Bronquiolectasias por tracción en el lóbulo inferior derecho. No se observan focos de condensación ni nódulos pulmonares de carácter sospechoso. Leve enfisema paraseptal y centrolobulillar. Atelectasia subsegmentaria en el lóbulo inferior derecho. Superficies pleurales y pericárdica sin alteraciones. Corazón de tamaño normal. Grandes vasos mediastínicos de calibre y trayecto normales. No se observa linfonodos mediastínicos aumentado de tamaño. Esqueleto torácico sin lesiones traumáticas ni infiltrativas evidentes.

Impresión:
Leve enfisema pulmonar.